TC de tórax
Hallazgos: Árbol traqueo-bronquial principal permeable. No se identifica imágenes de condensación ni nódulos pulmonares de carácter sospechoso. Persisten las opacidades pleuroapicales bilaterales. Se mantienen opacidades en vidrio esmerilado bilateral, de predominio en lóbulos inferiores y en menor cantidad en el lóbulo medio y segmento inferior de la língula asociadas a bronquiectasias, con características y patrón de distribución similar a estudio previo. Aisladas bronquiolectasias por tracción en el segmento basal posterior del lóbulo inferior izquierdo. No se observa panal. Pericardio sin alteraciones. No se observa derrame pleural. No se identifica linfonodos aumentados de tamaño. Grandes vasos mediastínicos de calibre y trayecto conservados. Corazón de tamaño normal. Esqueleto torácico sin lesiones de aspecto destructivo ni infiltrativo.
Impresión diagnóstica: Enfermedad pulmonar intersticial con patrón de NSIP fibrosa, morfológicamente estable.